Descripción de hallazgos: Árbol tráqueo-bronquial principal permeable. Grandes vasos mediastínicos de trayecto y calibre normal. Pulmones bien insuflados, sin sombras de condensación ni nódulos. No se observa derrame pleural. Adenopatia paraortica izquierda de 19 mm. a nivel de D11 Corazón de tamaño normal.
Impresión: Adenopatía paraortica.